TOMOGRAFÍA COMPUTADA DE TÓRAX
HALLAZGOS: Examen técnicamente adecuado, con buena opacificación de la arteria pulmonar y sus ramas. No se observan defectos de llene en el árbol arterial pulmonar compatibles con trombos. Tronco de la arteria pulmonar de 21 mm de diámetro. Cámaras cardiacas de tamaño conservado, con relación VD/VI < 1. Calcificaciones en vasos coronales. Aorta torácica de calibre normal. Placas ateromatosas calcificadas en aorta y troncos supraaórticos. No se observan linfonodos mediastínicos aumentados de tamaño. Linfonodos calcificados paratraqueales e hiliares derechos. No se observa derrame pleural ni pericárdico. Árbol traqueo-bronquial principal permeable. Engrosamiento de la pared bronquial y algunas bronquiolectasias en los segmentos basales. Retículo subpleural bilateral que compromete prácticamente todos los lóbulos, de distribución predominante subpleural y con mayor compromiso de los lóbulos inferiores, asociado a engrosamiento de los septos y opacidades en vidrio esmerilado de similar distribución. No se aprecia panalización. Opacidad nodular sólida de 13 mm de diámetro máximo (imagen 205/418), de bordes espiculados y con broncograma aéreo, localizado en el segmento medial del lóbulo medio. También se observan otras opacidades nodulares más pequeñas en el mismo lóbulo. Pequeños focos de relleno alveolar en segmento lateral del lóbulo inferior derecho. Nódulo subpleural de 8 mm en la periferia del segmento basal lateral izquierdo (imagen 269 / 418). Granulomas calcificados, de mayor tamaño basal derecho de 9 mm. Leve enfisema paraseptal, algo mayores segmentos superiores de ambos lóbulos inferiores. Cambios degenerativos de la columna dorsal. Incidentalmente en segmentos visualizados del abdomen se aprecia dilatación de la vía biliar de 15 mm.
IMPRESIÓN: Examen sin evidencias de tromboembolismo pulmonar. Nódulo pulmonar derecho de aspecto sospechoso. De estimarse necesario pudiera ser mejor caracterizado con PET CT. Signos de enfermedad pulmonar intersticial difusa, con patrón de probable UIP. Pequeños focos de relleno alveolar basales derechos, inespecíficos. Pudieran ser de origen inflamatorio infeccioso. Leve enfisema pulmonar. Ateromatosis aórtica y coronaria.